Informe de TC de tórax

Hallazgos:
Árbol tráqueo-bronquial principal permeable. Pulmones adecuadamente insuflados. Opacidades parenquimatosas subpleurales asociadas a leve engrosamiento pleural en los segmentos ápico-posteriores de ambos pulmones mayor a izquierda, de aspecto cicatricial. Quistes del espacio aéreo bilaterales de predominio en ambos lóbulos superiores, el mayor de ellos mide 29 mm a izquierda. Pequeña atelectasia basal subsegmentaria derecha. Pericardio sin alteraciones. Corazón de tamaño normal. Vasos mediastínicos de trayecto y calibre normales. No se observan linfonodos mediastínicos aumentados de tamaño. Esqueleto torácico sin lesiones traumáticas ni infiltrativas evidentes.

Impresión diagnóstica:
Quistes enfisematosos pulmonares bilaterales. Opacidades parenquimatosas superiores bilaterales de aspecto cicatricial, posiblemente secuelas de una TBC.